TOMOGRAFÍA COMPUTADA DE TÓRAX
HALLAZGOS: Se identifica defecto de llene intraluminal sugerente de trombo a nivel de la rama interlobar derecha e izquierda y en ramas segmentarias en forma bilateral, especialmente para el lóbulo inferior derecho. Tronco de la arteria pulmonar de calibre normal. Árbol traqueo bronquial principal permeable. No se observa dilatación de arterias bronquiales. Relación ventrículo derecho / ventrículo izquierdo mayor a 1. Aorta de calibre normal. No se observa derrame pleural. Parénquima pulmonar sin imágenes de condensación. No se observan linfonodos mediastínicos aumentados de tamaño. Sin derrame pericárdico.
IMPRESIÓN DIAGNÓSTICA: Tromboembolismo pulmonar bilateral, con signos de sobrecarga del ventrículo derecho.